TOMOGRAFÍA COMPUTADA DE TÓRAX

HALLAZGOS:
Persisten los nódulos pulmonares bilaterales, los de menor tamaño sin cambios significativos. La lesión de mayor tamaño se ubica en el lóbulo inferior izquierdo y presenta leve aumento de su tamaño, medía 3,3 x 2,8 cm. y actualmente mide 3,7 x 2,9. en ventana pulmonar. No han aparecido otros nódulos. No se observa derrame pleural. Corazón y grandes vasos sin cambios. Vía venosa con extremo en vena cava superior. Persisten adenopatías subcarinales, que han aumentado levemente de tamaño, la mayor de ellas mide 21 mm. en este control. También se observa un linfonodo hiliar izquierdo levemente aumentado de tamaño. No se observa lesiones óseas destructivas.

IMPRESIÓN:
Leve aumento de tamaño de la masa pulmonar izquierda. Leve aumento de tamaño de adenopatías mediastínicas.